TC DE TÓRAX
HALLAZGOS: Artefacto de movimiento. Adecuado contraste a nivel de arteria pulmonar y ramas segmentarias. Defectos de llene en ramas subsegmentarias del segmento posterior del lóbulo superior derecho, anterior del lóbulo superior izquierdo, língula y basales de los lóbulos inferiores compatibles con trombos. Arteria pulmonar de calibre normal, mide 20 mm en el tronco. Cámaras cardiacas de tamaño normal, sin desviación de septo y con relación VD/VI menor a 1. Leve derrame pericárdico. Aorta de calibre normal. Árbol tráqueo-bronquial principal permeable. No se observa imágenes de condensación. No se observa derrame pleural ni neumotórax. Linfonodos mediastínicos de tamaño normal. Quiste hidatídico hepático derecho de aproximadamente 53 mm, con contenido denso y gas en su espesor.
IMPRESIÓN DIAGNÓSTICA: Tromboembolismo pulmonar subsegmentario bilateral. Quiste hidatídico hepático complicado.